Tomografía computada de tórax
Hallazgos: Árbol tráqueo bronquial principal permeable. Grandes vasos mediastínicos de calibre y trayecto normal. Escasa placa de ateromatosis cálcica a nivel del arco aórtico. Pulmones adecuadamente insuflados sin imágenes condensación. En el segmento basal anterior del lóbulo inferior derecho se observa el nódulo pulmonar actualmente de 17 mm (previamente de 13 mm). En el segmento apical del lóbulo superior derecho, también se observa un nódulo de 5 mm, previamente de 4 mm. y en el basal anteromedial del LII un nódulo de 4 mm que medía 3 mm. El resto de los nódulos se encuentra de tamaño estable. No se observan nuevos nódulos. No se observa derrame pleural ni neumotórax. No se observa linfonodos mediastínicos aumentados de tamaño. Corazón de tamaño normal. No se observa derrame pericárdico. Nódulo tiroideo a nivel del istmo, con calcificaciones gruesas.
Impresión: Control de cáncer de recto con numerosos nódulos pulmonares de aspecto neoplásico, algunos de los cuales han aumentado de tamaño, en particular el ubicado en el lóbulo inferior derecho. Nódulos tiroideos con calcificaciones gruesas.